Descripción de hallazgos: Los nódulos pulmonares visualizados en examen previo presentan leve aumento de su tamaño. El nódulo del segmento anterior del lóbulo superior que medía 13 mm actualmente mide 15. El nódulo del segmento lingular que midía 7 actualmente mide 8 cm. El nódulo del segmento basal medial derecho no presenta cambios significativos, mide 6 mm. Superficies pleurales normales. Grandes vasos de configuración y calibre conservado. No se observan linfonodos hiliares o mediastínicos aumentados de tamaño. Vía venosa con extremo en vena cava.
Impresión diagnóstica: Leve aumento de tamaño (que se estima en un 11% aproximadamente) en los nódulos pulmonares vistos en estudio previo